Informe de TC de tórax

Hallazgos:
Tráquea y bronquios fuentes permeables. Grandes vasos mediastínicos de calibre y trayecto conservado. Pulmones bien insuflados. Presentan un patrón lineal reticular de predominio subpleural, con gradiente apico basal, asociado a bronquiectasias y bronquioloectasias por tracción y áreas de panalización. Esto ha progresado levemente respecto a estudios previos. Nódulo pulmonar de 5 mm observado en língula no ha variado con respecto a estudio previo. No se observa nuevos nódulos. Persisten linfonodos mediastínicos aumentados de tamaño. Calcificaciones parietales a nivel del arco aórtico y aorta descendente. Calcificación de arterias coronarias. Corazón de tamaño conservado. Pericardio sin alteraciones. Superficies pleurales sin alteraciones.

Impresión:
Enfermedad pulmonar difusa con patrón de UIP. Nódulo pulmonar de aspecto indeterminado estable desde el año 2010.